Hallazgos:
Árbol traqueo-bronquial principal permeable. Pulmones adecuadamente insuflados, sin imágenes de condensación ni nódulos. Leve aumento de las imágenes reticulares periféricas bilaterales asociado a bronquilectasias por tracción, con discreto gradiente apico-basal. Superficies pleurales y pericardio sin alteraciones. Corazón de tamaño normal. Grandes vasos mediastínicos de trayecto y calibre normales. Algunas placas de ateroma calcificadas aórticas. Tronco de arteria pulmonar de clibre conservado, mide 24 mm. No se observan linfonodos mediastínicos aumentados de tamaño. Cambios degenerativos de columna dorsal.

Impresión:
Signos leves de enfermedad pulmonar difusa fibrosante, con patrón posible UIP. Presenta discreto aumento con respecto a examen previo. Leve ateromatosis aórtica.